TC de tórax
Hallazgos: Traquea y bronquios principales permeables. Leve enfisema paraseptal y centrolobulillar en lobulos superiores. Escasos quistes de aspecto enfisematoso, de hasta 7 mm en ambos campos pulmonares. Bandas atelectasias en LSD y lingula. No se observan focos de condensacion ni nodulos. Vasos mediastinicos de tamaño normal. Calcificaciones parietales aortica y de arterias coronarias. Corazon de tamaño normal. Signos de una cirugia de revascularización miocardica. No se observa derrame pelural ni pericardico. Linfonodos mediastinicos levemente aumentados de tamaño, hasta 9 mm a nivel paratraqueal derecho. Signos de espondilosis dorsal. Quistes de ubicacion parapielica versus hidronefrosis bilateral (visualizacion parcial de riñones)
Impresión: Leve enfisema pulmonar. Ateromatosis aortica y coronaria. No hay evidencia de tromboembolismo pulmonar.